Tomografía computada de tórax
Hallazgos: En el presente control se observa que ha aumentado el neumotórax derecho, ha aumentado también la desviación de las estructuras vasculares mediastínicas hacia la izquierda. No ha variado la posición de un drenaje pleural que esta dirigido hacia el vértice, y existe un segundo drenaje que está en ubicación subcutánea subescapular derecha Ha aumentado el enfisema de partes blandas cérvico - torácico, extendiéndose hacia el hemitórax izquierdo. Ha aparecido neumomediastino. Persisten las opacidades pulmonares parenquimatosas bilaterales e
Impresión: Persiste de similar cuantía el derrame pleural bilateral. Tubo traqueal bien posicionado. Sonda enteral por esófago torácico, con extremo distal dirigido al abdomen.